TC de tórax

Hallazgos:
Árbol traqueo-bronquial principal permeable. Áreas parcheadas en vidrio esmerilado y de relleno alveolar, bilaterales, de localización peribroncovascular y subpleural con predominio en lóbulos inferiores. Superficies pleurales y pericardio sin alteraciones. Corazón de tamaño normal. Grandes vasos mediastínicos de trayecto y calibre normales. La aorta ascendente mide 28 mm, la descendente mide 22 mm. El tronco de la arteria pulmonar mide 25 mm. Adenopatía subaórtica de hasta 10 mm y axilares bilaterales hasta 13 mm. Aumento del tamaño de la glándula tiroides, multinodular. Hernia hiatal. Esqueleto torácico sin lesiones.

Impresión diagnóstica:
Áreas en vidrio esmerilado y condensaciones parcheadas multifocales bilaterales de posible origen infeccioso. Bocio difuso multinodular. Hernia hiatal.